Informe de TC de tórax

Hallazgos:
En el segmento superior del lóbulo inferior derecho ha aparecido un foco de condensación con excavación central, el cual no era visible en Tomografía previa. En este segmento existiìan previamente dos nódulos periféricos excavados que actualmente han confluido en una lesión de aproximadamente 2,5 cm. de diámetro. En el segmento basal posterior del lóbulo inferior derecho se observa otro foco de condensación que ha aumentado en relación a control previo. En el segmento anterior del lóbulo superior izquierdo han aparecido dos pequeñas imágenes nodulares cavitadas de pared fina, no mayores de 1 cm. de diámetro las que no estaban presentes en TAC previo. Las restantes lesiones nodulares preexistentes han disminuido de tamaño o bien permanecen estables con un mayor componente de cavitación, observandose sus paredes más finas. No se observa derrame pleural. El árbol traqueo bronquial principal se observa permeable. Discreto aumento de tamaño de algunos linfonodos mediastínicos. Cámaras cardiacas de tamaño normal.

Impresión:
Émbolos sépticos, con formación de dos focos de condensación excavados en el lóbulo inferior derecho y aparición de dos nódulos pulmonares. Las restantes lesiones impresionan estar evolucionando hacia la resolucion.